Tomografía computada de tórax
Hallazgos: Tráquea y bronquios principales permeables. Pulmones hipo insuflados, con menor volumen del pulmón derecho. En ambos lóbulos inferiores se identifican focos de condensación y atelectasia que presentan incurvación de los vasos y bronquios comprometidos, asociado a retracción de las cisuras en forma curva, con aspecto de atelectasia redonda. Estas lesiones se encuentran en íntima relación con engrosamientos de la pleura que conforman placas, algunas parcialmente calcificadas, distribuidas principalmente en relación al pulmón derecho y en las cúpulas diafragmáticas, que alcanzan un espesor máximo de 19 mm Bandas parenquimatosas bilaterales en relación a las placas pleurales descritas. No se observan nódulos pulmonares sospechosos. Grandes vasos mediastínicos de calibre y trayecto normales. El tronco de la arteria pulmonar mide 28 mm, la aorta ascendente 35 mm y la aorta descendente 28 mm, de diámetro transverso respectivamente. Placas de ateromas calcificadas en arterias coronarias y en la aorta. Corazón de tamaño normal. Pericardio sin alteraciones. Calcificaciones de los velos valvulares aórticos. Linfonodos mediastínicos menores a 10 mm de diámetro, algunos calcificados Escoliosis de la columna dorsal alta de convexidad izquierda, que determina asimetría de la caja torácica con menor tamaño a derecha. No se identifican lesiones destructivas en el esqueleto torácico. Imágenes redondeadas hipodensas de hasta 7 mm en el lóbulo hepático izquierdo y otra de 10 mm en la periferia del lóbulo hepático derecho, que pueden corresponder a quistes. Parénquima renal adelgazado bilateralmente. Ambos riñones presentan algunas imágenes redondeadas, hipodensas, de hasta 8 mm, que pueden corresponder a quistes. Divertículos de colon transverso y descendente, sin complicación en los segmentos visibles en este estudio.
Impresión: Placas pleurales parcialmente calcificadas bilaterales, de predominio derecho y en ambos diafragmas que son compatibles con enfermedad pleural por asbesto. Lesiones pulmonares redondeadas en ambos lóbulos inferiores, con aspecto de atelectasias redondas. Ateromatosis cálcica de la aorta y de las arterias coronarias.